Tomografía computada de tórax

Descripción de hallazgos:
Árbol tráqueo-bronquial principal permeable. Pequeñas opacidades nodulares condensantes y en vidrio esmerilado en el lóbulo medio, en los segmentos basales anterior y medial del lóbulo inferior derecho y en el segmento superior del lóbulo inferior izquierdo, de distribución peribroncovascular, algunas con disposición de árbol en brote. Granulomas calcificados de hasta 8 mm en el segmento apicoposterior del lóbulo superior izquierdo, benignos. Superficies pleurales y pericardio sin alteraciones. No se observa derrame pleural. Corazón de tamaño normal. Grandes vasos mediastínicos de trayecto y calibre normales. Ateromatosis cálcica aórtica y de vasos coronarios. Numerosos linfonodos mediastínicos calcificados. No se observa linfonodos mediastínicos aumentados de tamaño. No se observan lesiones de carácter agresivo en el esqueleto torácico. Gran hernia hiatal paraesofágica, con ascenso del fondo gástrico hacia el tórax, en disposición mesenterio-axial.

Impresión:
Signos de bronquiolitis infecciosa. Gran hernia hiatal. Ateromatosis cálcica aórtica y de vasos coronarios.